Informe de TC de tórax

Hallazgos:
En ambas bases pulmonares se identifica panalizacion, retículo intralobulillar, bronquiectasias y bronquiolectasias, sin variaciones significativas respecto a estudio anterior. Opacidades periféricas en ambos lóbulos superiores asociadas a bronquiolectasias por tracción. En el mediastino los grandes vasos son de trayecto habitual. Aorta de calibre normal. El tronco de la arteria pulmonar mide 33 mm. Linfonodos mediastínicos discretamente aumentados de tamaño. No observo derrame pleural ni neumotórax. Dilatación del esófago toráxico, con nivel hidroaéreo en su interior , sin cambios.

Impresión:
Enfermedad pulmonar difusa secundaria a esclerodermia, sin cambios respecto a estudio previo. Dilatación del tronco de la arteria pulmonar.